INFORME DE TC DE TÓRAX
ANTECEDENTES: fiebre de sin foco.
DESCRIPCIÓN DE HALLAZGOS: Tráquea y bronquios principales permeables. Estructuras vasculares mediastínicas de calibre normal. Placas ateromatosas aorticas calcificadas. No se observa linfonodos mediastínicos aumentados de tamaño. No se observa foco de condensación. Finas bandas atelectásicas bibasales. No se observa derrame pleural. Corazón de tamaño normal. Calcificaciones en arterias coronarias.
IMPRESIÓN: Sin evidencia de foco infeccioso intratorácico.